Tomografía computada de tórax
Hallazgos: Árbol traqueo-bronquial principal permeable. No se observa imágenes de condensación. Nódulos calcificados de 4 mm en el segmento basal anterior del lóbulo inferior izquierdo y de 2 mm en la língula. Leve enfisema paraseptal en lóbulos superiores. Superficies pleurales y pericardio sin alteraciones. Corazón de tamaño normal. Grandes vasos mediastínicos de trayecto y calibre normales, permeables. Placas de ateroma parcialmente calcificadas parietales aórticas y en troncos supraaórticos. Masa de partes blandas en la pared tórácica inferior derecha, de aproximadamente 88 x 23 x 60 mm en sus diámetros anteroposterior, transverso y longitudinal respectivamente, captante de contraste, de bordes mal definidos, que compromete los planos musculares, adiposo subcutáneo y cutáneo, con destrucción de los cartílagos costales adyacentes y un pequeño nódulo de 12 mm que protruye a través de la piel. Esta masa además se extiende al tejido adiposo extrapleural del segmento medial del lóbulo medio. Linfonodos retropectorales y axilares derechos de hasta 11 mm y en la cadena mamaria derecha de hasta 6 mm. Linfonodos calcificados subcarinal e hiliar izquierdo. Esqueleto torácico sin lesiones traumáticas ni infiltrativas evidentes. Nódulo suprarrenal derecho 18 mm con densidad de tejido adiposo (-6 UH) y nódulo suprarrenal sólido izquierdo de 13 mm, con realce tras la administración de medio contraste. Cálculo calcificado en el lumen vesicular.
Impresión: Masa de partes blandas multicompartimental de la pared torácica inferior derecha de aspecto neoplásico. Entre los diagnósticos diferenciales considerar lesión sarcomatosa versus síndrome linfoproliferativo. Pequeñas adenopatías mamarias internas, axilares y retropectorales derechas. Nódulo suprarrenal derecho con caracteres de adenoma y nódulo suprarrenal izquierdo de naturaleza indeterminada. Leve enfisema pulmonar. Colelitiasis.